Informe de TC de tórax
Hallazgos: Tráquea y bronquios principales permeables. Múltiples opacidades pulmonares aplanadas, que se corresponden con áreas de consolidación visibles en estudio previo, no se ve nuevas opacidades que sugieran condensación actual. Derrame pleural izquierdo de moderada cuantía, sin realce a las hojas pleurales, determina atelectasia en el lóbulo inferior izquierdo. En el mediastino de la aorta y la arteria pulmonar son de calibre normal y permeables. Corazón de tamaño aumentado. Existe una masa mediastínica posterior que ha aumentado de tamaño con respecto al estudio previo, ubicada por detrás de la aorta descendente, en relación a una lesión vertebral lítica. Múltiples masas de partes blandas de la pared torácica en relación a lesiones líticas costales la de mayor tamaño inferior izquierda, estas masas descritas han aumentado de tamaño al comparar con estudio previo. Derrame pleural derecho de leve cuantía.
Impresión diagnóstica: Sin signos de tromboembolismo actual. Control de mieloma con múltiples masas de la pared torácica y en relación a la columna dorsal, las que han aumentado de tamaño respecto a control previo. Atelectasia del lóbulo inferior izquierdo. Derrame pleural bilateral mayor a izquierda. Múltiples áreas opacidades pulmonares bilaterales que correspondían a focos de consolidación en estudio previo, de menor densidad, no se advierte nuevos de focos de consolidación ni lesiones pulmonares cavitadas.